Tomografía computada de tórax

Antecedentes:
No se dispone en orden médica.

Hallazgos:
Vía aérea principal permeable. Tráquea con morfología en sable y leve engrosamiento de las paredes bronquiales. No se observan imágenes de condensación pulmonar. Opacidad nodular mal delimitada de 5 mm de diámetro en el segmento apicoposterior del lóbulo superior izquierdo (imagen 95), no se observan otros nódulos pulmonares mayores a 5 mm de diámetro. Enfisema pulmonar bilateral paraseptal sustancial y centrolobulillar confluente , heterogéneo, de predominio los lóbulos superiores. Corazón de tamaño normal. Grandes vasos mediastínicos de calibre y trayecto normales. Tronco de la arteria pulmonar mide 20 mm de diámetro. Ateromatosis aórtico-coronario. Superficies pleurales sin alteraciones. Pericardio fino. No se observan linfonodos mediastínicos aumentado de tamaño. No se observan lesiones óseas traumáticas ni destructivas en el esqueleto torácico.

Impresión:
Enfisema bilateral centrolobulillar confluente y paraseptal sustancial. Opacidad nodular en el lóbulo superior izquierdo, indeterminado. Se sugiere controlar en 6-12 meses. Tráquea en morfología en sable y engrosamiento bronquial leve. Ateromatosis aórtica-coronaria.